TC de tórax

Hallazgos:
Vía aérea principal permeable. Leve engrosamiento bronquial. Focos de vidrio esmerilado parcheados peribroncovasculares en los lóbulos superiores e inferiores, con mayor compromiso del lóbulo superior izquierdo. No se observa focos de condensación ni nódulos. Tampoco derrame pleural. Ascenso del la cúpula frénica derecha. Grandes vasos mediastínicos permeables y de calibre conservado. Placas de ateroma calcificadas parietales aórticas y en los troncos supraaórticos. Corazón aumentado de tamaño por dilatación de las aurículas. Leve derrame pericárdico. Calcificaciones en arterias coronarias. Marcapasos en región pectoral derecha, con extremo de electrodo en el tercio apical del VD. No se observaron adenopatías ni lesiones óseas.

Impresión diagnóstica:
Sin evidencias de diseminación torácica. Focos de vidrio esmerilado bilaterales, posiblemente de origen inflamatorio. Cardiomegalia, por dilatación biauricular. Leve derrame pericárdico. Ateromatosis aortocoronaria.